Informe de TC de tórax

Descripción de hallazgos:
Árbol tráqueo-bronquial principal permeable. Grandes vasos mediastínicos de trayecto y calibre normal. Pulmones hipoinsuflados. Nódulo de 2,5 mm en el segmento superior del LII. Dos nódulos de 2 mm en el lobulo medio. No se observa derrame pleural. No se observa linfonodos mediastínicos aumentados de tamaño. Adenopatía hiliar derecha de 14 mm de diámetro e hiliar izquierda de Corazón de tamaño normal.

Impresión:
Pequeños nodulos pulmonares de naturaleza indeterminada. Adenopatías hiliares.